Informe de TC de tórax
Hallazgos: Examen técnicamente adecuado, con buena opacificación de la arteria pulmonar y sus ramas. Defectos de llene centrales, compatibles con trombo agudo que comprometen las ramas es para los segmentos apical y anterior del lóbulo superior derecho y la rama para el segmento basal posterior del lóbulo inferior derecho, también se identifica defecto de llene central desde el origen de la arteria pulmonar izquierda, hasta el origen de ramas para segmento lingular superior e inferior, y en el origen de la rama para los segmentos basal anteromedial y basales posteriores a izquierda. Tronco de la arteria pulmonar de de 25 mm de diámetro. Aumento de tamaño global de las cámaras cardiacas, con relación VD/VI > 1. Electrodo de marcapasos bicameral en posición de orejuela derecha y ápex ventricular derecho. No se observa derrame pericárdico. Grandes vasos mediastínicos de calibre conservado, placas ateroma parcialmente calcificado del arco aórtico. Catéter yugular derecho y todos catéteres subclavios izquierdos con extremo distal insinuado en la aurícula derecha. No se observan linfonodos mediastínicos aumentados de tamaño. Ha aparecido moderado derrame pleural bilateral, mayor a derecha. Árbol traqueo-bronquial principal permeable. No se observan imágenes de condensación ni nódulos. Atelectasia completa del lóbulo inferior derecho. Atelectasia de los segmentos basales del lóbulo inferior izquierdo. No han aparecido lesiones óseas de aspecto agresivo. Líquido libre peritoneal. Cambios postquirúrgicos de hepatectomía parcial.
Impresión: Signos de trombo embolismo pulmonar bilateral con signos de sobrecarga cardíaca derecha. Ateromatosis aórtica. Moderado derrame pleural bilateral. Atelectasia del lóbulo inferior derecho y de los segmentos basales del lóbulo inferior izquierdo. Cambios postquirúrgicos de hepatectomía parcial con moderada ascitis.